HALLAZGOS:
Árbol traqueo bronquial principal permeable. En el segmento ápico posterior del lóbulo superior izquierdo se observa una imagen nodular mixta, con un área sólida y otra en vidrio esmerilado, que mide 14 mm. Bula subpleural de 10 mm en el segmento superior del lóbulo inferior derecho. Atelectasia pasiva de segmentos basales posteriores de ambos lóbulos inferiores. Neumotórax bilateral de leve cuantía, su espesor no supera los 15 mm. No observo desplazamiento de las estructuras mediastínicas. La aorta torácica y las arterias coronarias muestran calcificaciones. Arteria pulmonar de calibre normal. Corazón de tamaño normal. Enfisema subcutáneo en la pared torácica izquierda y hemiabdomen izquierdo. Colección laminar hiperdensa con algunas burbujas de gas en la región retroesternal en el contexto post quirúrgico reciente. Hay un leve neumomediastino. Leve derrame pleural bilateral.

IMPRESIÓN:
Neumotórax bilateral de leve cuantía, sin signos de estar a tensión. Pequeña bula subpleural en lóbulo inferior derecho. Neumomediastino leve y enfisema subcutáneo de la pared torácica izquierda. El nódulo mixto descrito en el lóbulo superior izquierdo se sugiere controlar nuevamente con tomografía computada en tres meses. Leve derrame pleural bilateral.